TC de tórax

Hallazgos:
Examen técnicamente adecuado, con buena opacificación de la arteria pulmonar y sus ramas. No se observan defectos de llene en el árbol arterial pulmonar compatibles con trombos. Tronco de la arteria pulmonar de 32 mm de diámetro. Corazón aumentado de tamaño a expensas de cavidades izquierdas, con una relación VD/VI menor a 1. Aorta torácica sin alteraciones evidentes. Adenopatías prevasculares, hiliares derechas, paratraqueales inferiores bilaterales y cervicales de hasta 17 mm. Vía aérea central permeable. No se observa focos de condensación. Opacidades en vidrio esmerilado bilaterales, parcheadas, de predominio en este decúbito, más evidentes a derecha, asociado a engrosamiento septal liso bibasal. Derrame pleural moderado a derecha. Esqueleto torácico sin lesiones traumáticas ni destructivas evidentes.

Impresión diagnóstica:
Examen negativo para tromboembolismo pulmonar. Opacidades en vidrio esmerilado bilaterales, pueden estar en contexto inflamatorio infeccioso. Cardiomegalia. Dilatación de la arteria pulmonar. Signos de congestión pulmonar, mayor a derecha. Derrame pleural derecho moderado. Adenopatías mediastínicas, posiblemente reactivas.